Tomografía computada de tórax
Descripción de hallazgos: Adecuada opacificación de la arteria pulmonar y sus ramas principales, no identificando defectos de llene sugerentes de tromboembolismo pulmonar en el árbol arterial. Cambios postquirúrgicos de prótesis valvular mecánica en posición mitral. Cardiomegalia global, con marcada dilatación de ambas aurículas y algo menos del VD. Pericardio fino, sin derrame. No se observa derrame pleural. Grandes vasos mediastínicos de calibre conservado. Tronco de la arteria pulmonar de 24 mm. Aorta torácica con finas calcificaciones en el arco. Árbol traqueobronquial principal permeable. Imágenes de impactación de la vía aérea pequeña en lóbulos superiores. Opacidades en vidrio esmerilado y de relleno alveolar hacia el aspecto posterior de ambos lóbulos superiores e inferiores. Se asocia a engrosamiento de los septos y de las paredes bronquiales. Algunos focos en vidrio esmerilado muestran morfología algo nodular. Foco de condensación nodular e irregular en el segmento posterior del lóbulo superior derecho de 20 mm, marginado por vidrio esmerilado y con algunas imágenes de broncograma aéreo. Bandas parenquimatosas y atelectasias bibasales. Numerosos pequeños nódulos pulmonares bilaterales de distribución aleatoria de hasta 4 mm. Leve enfisema paraseptal de predominio apical. Linfonodos mediastínicos menores de 10 mm. Adenopatías hiliares bilaterales de hasta 11 mm a izquierda. Esqueleto torácico sin lesiones agresivas evidentes.
Impresión diagnóstica: Estudio sin evidencia de tromboembolismo pulmonar. Opacidades en esmerilado bilaterales de aspecto inflamatorio infeccioso. La lesión nodular en lóbulo superior derecho, si bien también puede ser de etiología inflamatoria infeccioso, no es descartable un origen neoplásico, por lo que lo que se sugiere controlar su evolución. Pequeños nódulos pulmonares bilaterales de naturaleza indeterminada. Leve enfisema paraseptal. Cambios postquirúrgicos de reemplazo valvular mitral con prótesis mecánica. Cardiomegalia global, con marcada dilatación de ambas aurículas. Adenopatías hiliares bilaterales.